Tomografía computada de tórax

Descripción de hallazgos:
Árbol tráqueo-bronquial principal permeable. Grandes vasos mediastínicos de trayecto y calibre normal. La aorta ascendente mide 2.58 cm, la aorta descendente mide 2.23. El tronco de la arteria pulmonar mide 2.4 cm. Todos en rango normal. Tubo orotraqueal con extremo distal a 2.9 cm de la carina. Sonda naso gastrica bien posicionada. Pulmones bien insuflados. En el segmento apical del lóbulo superior derecho se observa un nódulo de 5.6 mm. Atelectasias subsegmentarias bibasales. No se observa derrame pleural. No se observa linfonodos mediastínicos aumentados de tamaño. Corazón de tamaño normal. El examen en ventana ósea no evidencia alteraciones. Cortes altos del abdomen sin alteraciones significativas que consignar. Vía venosa ingresa por vena subclavia derecha con extremo distal en vena innominada (braquiocefálica izquierda)

Impresión:
Sin hallazgos sugerentes de enfermedad linfoproliferativa en el tórax. Nódulo pulmonar derecho de aspecto indeterminado. Se sugiere controlar.